Hallazgos: Árbol traqueo-bronquial principal permeable. Han aparecido numerosas densidades centrolobulillares y focos de condensación lobulillares bilaterales predominantes en los lóbulos inferiores, asociados a áreas de atenuación en vidrio esmerilado y septos interlobulillares engrosados. Superficies pleurales y pericardio sin alteraciones. Corazón de tamaño normal. Leve dilatación de la aorta ascendente, restantes grandes vasos mediastínicos de calibre normal. Catéter venoso central yugular interno izquierdo, con su extremo en vena cava superior. No se observan linfonodos mediastínicos aumentados de tamaño. Esqueleto torácico sin lesiones.
Impresión diagnóstica: Hallazgos compatibles con enfermedad infecciosa multifocal. . Leve dilatación de la aorta ascendente.